Informe de TC de tórax
Hallazgos: Tráquea y bronquios principales permeables. En el segmento anterior del lóbulo superior derecho se observa una pequeña opacidad nodular con centro radiolúcido de 3 mm. En situación paracisural menor se aprecia un nódulo denso, de 2-3 mm. que puede corresponder a un granuloma. En el lóbulo superior izquierdo se observa un nódulo con densidad en vidrio esmerilado de 9 mm. de diámetro ubicado en el segmento ápico posterior. Dos pequeños nódulos también en vidrio esmerilado se visualizan en este lóbulo y otro en el segmento superior del lóbulo inferior izquierdo, este último de 6 mm. En el lóbulo inferior izquierdo también se observa un pequeño nódulo de 3 mm. No se observan focos de condensación ni signos de enfermedad intersticial. En el mediastino los grandes vasos tienen configuración y calibre conservado. Corazón de tamaño normal. No se observan linfonodos mediastínicos aumentados de tamaño. Pequeño nódulo tiroídeo izquierdo hipodenso de 8 mm. de diámetro aproximadamente.
Impresión: Nódulos pulmonares bilaterales de aspecto tomográfico indeterminado, con nódulo en vidrio esmerilado de mayor tamaño en el segmento ápicoposterior del lóbulo superior izquierdo. Se sugiere controlar 3 meses. Pequeño nódulo tiroídeo izquierdo.